Tomografía computada de tórax
Hallazgos: Examen técnicamente adecuado, con buena opacificación de la arteria pulmonar y sus ramas. No se observan defectos de llene en el árbol arterial pulmonar compatibles con trombos. Tronco de la arteria pulmonar de 25 mm de diámetro. Cámaras cardiacas de tamaño conservado, con relación VD/VI < 1. Grandes vasos mediastínicos sin alteraciones. No se observan linfonodos mediastínicos aumentados de tamaño. Superficies pleurales. Leve cantidad de derrame pericárdico. Árbol traqueo-bronquial principal permeable. Pulmones adecuadamente insuflados, sin imágenes de condensación. Bandas atelectásicas subsegmentarias en segmento superior del LID, basal antero-medial del LII y língula. Nódulo calcificado de 2 mm en segmento basal lateral del lóbulo inferior derecho y otro de 3 mm en segmento basal lateral del LII.
Impresión diagnóstica: Examen sin evidencias de tromboembolismo pulmonar. Bandas atelectásicas subsegmentarias en segmento superior del LID, basal antero-medial del LII y língula. Pequeños nódulos pulmonares calcificados bilaterales.